Tomografía computada de tórax

Descripción de hallazgos:
Vía aérea central principal permeable. No se identifican focos de condensación ni nódulos pulmonares sospechosos. Pequeña opacidad nodular poligonal adyacente a la cisura menor que mide 3 mm, posiblemente un linfonodo intrapulmonar. Fnas líneas atelectásias en ambas bases pulmonares. Corazón de tamaño normal. Cambios postquirúrgicos de revascularización miocárdica y calcificaciones coronarias. Grandes vasos mediastínicos de calibre normal y permeables. Placas ateromatosas mixtas en la aorta torácica y troncos supraaórticos. Superficies pleurales en pericardio sin alteraciones. No observo linfonodos mediastínicos mayores de 10 mm. Adenopatías en ligamento pulmonar paraaórtica derecha de 10 mm y retrocrurales bilaterales de hasta 8 mm. Esqueleto torácico sin lesiones agresivas evidentes. Cambios degenerativos en columna dorsal. Suturas de esternotomía en línea media. Glándula tiroides aumentada de tamaño de forma difusa.

Impresión diagnóstica:
Estudio sin evidencia de diseminación intratorácica de primario conocido. Adenopatías paraaórtica y retrocrurales de naturaleza indeterminada. Cambios postquirúrgicos de revascularización miocárdica. Enfermedad ateromatosa aortocoronaria y de vasos supraaórticos. Bocio.